Tomografía computada de tórax

Hallazgos:
Árbol traqueo-bronquial principal permeable. Leve dilatación bronquiolar basal izquierda. Pulmones sin imágenes de condensación ni nódulos sospechosos. Nódulos calcificados bilaterales, benignos. Bandas atelectásicas bibasales. Superficies pleurales y pericardio sin alteraciones. Corazón de tamaño normal. Calcificaciones en arterias coronarias. Grandes vasos mediastínicos de trayecto y calibre normales. No se observan linfonodos mediastínicos aumentados de tamaño. No se observa lesiones óseas destructivas. Foco de enostosis en cuerpo vertebral dorsal medio.

Impresión:
Examen sin evidencias de diseminación torácica. Ateromatosis coronaria.